Informe de TC de tórax
Hallazgos: Leucemia mieloide aguda, estudio pretrasplante de médula ósea. Se cuenta con examen del 17 de agosto para comparar. Hallazgos. Vía aérea principal permeable. No se observa focos de condensación ni nódulos pulmonares de carácter sospechoso. Se ha resuelto el patrón intersticial descrito previamente. No se observa derrame pleural ni neumotórax. Grandes vasos mediastínicos de calibre conservado. Corazón de tamaño normal. No se observa derrame pericárdico. Linfonodos mediastínicos de tamaño normal. Sin lesiones óseas de carácter agresivo.
Impresión diagnóstica: Sin hallazgos patológicos.